Hallazgos: Árbol traqueo-bronquial principal permeable. Dilatación bronquial cilíndrica basal bilateral. Pulmones sin imágenes de condensación ni nódulos sospechosos. Focos de engrosamiento intersticial reticular bibasales inespecífico. Superficies pleurales y pericardio sin alteraciones. Corazón de tamaño normal. Calcificaciones en el anillo la válvula mitral. Aorta torácica de trayecto y calibre conservado. Aumento calibre del tronco de la arteria pulmonar, mide 33 mm. Placas de ateroma calcificadas en aorta, vasos supra-aórticos y coronarias. No se observan linfonodos mediastínicos aumentados de tamaño. Esqueleto torácico con espondilosis dorsal y lesiones osteofíticas. Hernia hiatal con desplazamiento del fondo gástrico.
Impresión: No se observan signos de diseminación en el tórax Bronquiectasias cilíndricas basales. Focos de engrosamiento intersticial bibasal, de tipo inespecífico Ateromatosis de aorta, vasos supra-aórticos y coronarias. Hernia hiatal.